Informe de TC de tórax
Hallazgos: Aorta torácica de trayecto y calibre conservado, sin evidencias de disección o hematoma. Placas de ateroma en el cayado aórtico, aorta descendente y troncos supraaórticos, sin signos de complicación. Circulación pulmonar evaluable en la región central, sin evidencias de trombos. Corazón de tamaño normal. Infiltración adiposa del miocardio del VI y disminución del grosor en la región septal y apical. Linfonodos hiliares y mediastínicos sin alteraciones. Tráquea y bronquios permeables. Enfisema pulmonar centro lobulillar y para-septal de predominio en lóbulos superiores y fibrosis pulmonar en las regiones inferiores caracterizado por opacidades lineales, bronquiectasias por tracción y panalización, especialmente en las regiones posteriores. No se observa nódulos sospechosos. No se observa derrame pleural.
Impresión diagnóstica: Examen sin evidencias de disección o hematoma aórtico. Arterioesclerosis aórtica. Disminución del grosor miocardio y reemplazo adiposo en el VI que puede ser secuelas de un evento isquémico. Enfisema asociado fibrosis pulmonar.